TC DE TÓRAX

DESCRIPCIÓN DE HALLAZGOS:
Sospecha de tromboembolismo pulmonar, neumonía multifocal. Hallazgos. Contraste subóptimo de las ramas periféricas de la arteria pulmonar, adecuado a nivel central. En estas condiciones no se observa defectos de llenado que sugieran trombos. Dilatación del tronco arterial pulmonar, mide 34 mm. Aorta permeable y de calibre normal. Corazón de tamaño normal, no se observa derrame pericárdico. Derrame pleural laminar bilateral. Catéter yugular izquierdo con extremo distal en vena cava superior y catéter central periférico derecho con extremo distal en aurícula derecha. Linfonodos mediastínicos menores de 10 mm. Sonda enteral avanzada a estómago. Vía aérea principal permeable. Tubo traqueal en posición baja, a nivel de la carina. Extensos focos de condensación que comprometen la totalidad de los lóbulos inferiores y los segmentos posteriores de los lóbulos superiores, el resto del parénquima no condensado presenta vidrio esmerilado difuso asociado a leve engrosamiento septal. Sin lesiones óseas de carácter agresivo.

IMPRESIÓN DIAGNÓSTICA:
Sin evidencias de tromboembolismo pulmonar. Signos de hipertensión pulmonar. Extensa neumonía multifocal. Derrame pleural laminar bilateral. Tubo traqueal en posición baja.